Hallazgos: Tráquea y bronquios centrales permeables. Persisten múltiples nódulos pulmonares, entre los cuales se compara: La lesión cavitada del segmento anterior del lóbulo superior derecho, que en estudio previo medía 33 x 24 mm. mm actualmente mide 33 x 20. El maximo grosor de la pared que antes alcanzaba los 7 mm actualmente no sobrepasa los 3 mm. La opacidad alargada en el segmento apical del lóbulo superior derecho que en el estudio previa medía 29 mm no presenta cambios. Opacidad plana lingular que en estudio previo medía 21 mm, no presenta cambios. El nódulo del segmento lingular inferior que en el estudio previo media 11 mm (serie IV imagen 106) en el estudio actual mide 3 mm (serie 2 imagen 121 . Nódulo basal posterior del lóbulo inferior izquierdo que en estudio previo medía 7 mm. (serie 4 imagen 133), en el estudio actual mide 4 mm (serie 2 imagen 137). No ha variado el enfisema pulmonar. En el mediastino no se demostró adenopatías. Corazón y grandes vasos de calibre y trayecto normal. Hipertrofia de arterias bronquiales. No se observa derrames pleural ni pericárdico.
Impresión diagnóstica: Control de neoplasia pulmonar diseminada, con múltiples nódulos pulmonares compatibles con implantes secundarios, con estabilidad de algunos y disminución de tamaño de aquellos que habían aumentado de tamaño en control previo.